HALLAZGOS:
Vía aérea principal permeable. Engrosamiento bronquial en el pulmón derecho. Extenso foco de condensación que compromete los segmentos apical y posterior del lóbulo superior derecho, presenta densidad heterogénea, con áreas hipodensas centrales, se acompaña extenso vidrio esmerilado asociado a engrosamiento septal constituyendo un patrón de "en empedrado". Otro foco de condensación periférico en el segmento posterior del mismo lóbulo. Pequeño nódulo pulmonar de 5 mm en el segmento anterior del lóbulo superior derecho, sin cambios. Opacidad nodular con broncograma aéreo en el segmento apicoposterior de lóbulo superior izquierdo de 12 mm, subpleural, sin variaciones. Pequeño quiste aéreo pared fina de la língula, inespecífico. Algunas densidades centrolobulillares periféricas e impactaciones mucosas de la vía aérea distal en el lóbulo medio. Leve derrame pleural bilateral. Grandes vasos mediastínicos permeables y de calibre conservado. Corazón de tamaño normal. No se observa derrame pericárdico. Linfonodos hiliares derechos aumentados de tamaño hasta 10 mm, algunos con centro hipodenso. Glándula tiroides con nódulos hipodensos bilaterales. No se observa lesiones óseas infiltrativas.

IMPRESIÓN DIAGNÓSTICA:
Extensa condensación del lóbulo superior derecho, posiblemente origen infeccioso. Dado los antecedentes, considerar además etiología fúngica. Nódulos pulmonares de lóbulos superiores, sin cambios. Leve derrame pleural bilateral. Adenopatías hiliares derechas. Nódulos tiroideos.